TC DE TÓRAX
DESCRIPCIÓN DE HALLAZGOS: Vía aérea principal permeable, con abundantes secreciones en los bronquios fuentes, especialmente en el derecho. Dilatación de la tráquea y engrosamiento difuso de las paredes bronquiales. No se observa focos de condensación. Enfisema paraseptal sustancial y centroacinar confluente moderado a extenso. Nódulos pulmonares sólidos de 5 mm en el segmento apical del lóbulo superior derecho (imagen 74), en el segmento medial del lóbulo medio, de 6 mm (imagen 208) y de 5 mm en el segmento apicoposterior de lóbulo superior izquierdo (imagen 95). Leve derrame pleural bilateral. Atelectasias bibasales. Grandes vasos mediastínicos permeables y de calibre conservado. Placas de ateroma hipodensas y parcialmente calcificadas parietales aórticas. La aorta descendente tiene trayecto tortuoso. Corazón de tamaño conservado. No se observa derrame pericárdico. No se observa adenopatías. Glándula tiroides heterogénea, con algunos pequeños nódulos hipodensos bilaterales. Deformidad de columna dorsolumbar. No se observa lesiones óseas infiltrativas.
IMPRESIÓN DIAGNÓSTICA: Extenso enfisema pulmonar. Nódulos pulmonares bilaterales de naturaleza indeterminada. Ateromatosis aórtica. Nódulos tiroideos.